Informe de TC de tórax

Hallazgos:
Árbol tráqueo bronquial principal permeable. Masa espiculada del lóbulo inferior derecho, en segmento basal posterior que mide 4 cm en diámetro antero posterior y 1.7 cm de diámetro transverso, este último disminuido discretamente respecto a control previo. Persisten diminutos nódulos en lóbulo superior izquierdo donde se visualiza dos en segmento ápico posterior y 1 en segmento anterior, los que miden aproximadamente 2 mm, y el nódulo de aproximadamente 3 mm en segmento basal posterior del lóbulo inferior derecho. No se han agregado nuevos nódulos pulmonares. No se observa derrame pleural. En el mediastino no hay adenopatías y los grandes vasos son de trayecto normal, persiste aumento de calibre en la arteria pulmonar. Corazón de tamaño normal. Mínimo derrame pericárdico. Persiste lesiones óseas escleróticas, vertebrales, del esternón - arco costal anterior a derecha, sin variaciones.

Impresión:
Leve disminución del diámetro transversal de la lesión primaria. Resto del estudio sin variaciones significativas.